Informe de TC de tórax

Hallazgos:
Árbol tráqueo-bronquial principal permeable. Grandes vasos mediastínicos de trayecto y calibre normal. Pulmones bien insuflados, sin imágenes de condensación. Los pequeños nódulos sólidos bilaterales visualizados en estudio previo no presentan cambios. El nódulo en vidrio esmerilado en segmento apicoposterior de LSI persiste, actualmente mide 10 mm. No se observa derrame pleural. No se observa linfonodos mediastínicos aumentados de tamaño. Corazón de tamaño normal.

Impresión:
Nódulos pulmonares de naturaleza indeterminada estables. Nódulo en vidrio esmerilado persistente en el segmento apicoposterior lóbulo superior izquierdo. No es posible diferenciar entre un foco de fibrosis focal, hiperplasia adenomatosa atípica y un foco neoplásico (adenocarcinoma). Se sugiere considerar estudio histológico